TOMOGRAFÍA COMPUTADA DE TÓRAX
HALLAZGOS: Aorta torácica de calibre y trayecto conservados en todos sus segmentos. Medidas de la aorta: Segmento Medida (mm) Anillo valvular aórtico 21 Porción sinusal 28 Unión sino-tubular 21 Aorta ascendente proximal 22 Aorta ascendente distal 23 Arco aórtico transverso 20 Arco aórtico distal 21 Istmo 21 Aorta descendente 19 Aorta infradiafragmática 20 Aorta a la altura del tronco celíaco 18 Aorta a la altura de la arteria mesentérica superior 16 Aorta a la altura de las arterias renales 13 Aorta infrarrenal 13 Tronco de la arteria pulmonar de 24 mm de diámetro. Corazón de tamaño normal. Linfonodos mediastínicos de tamaño normal. Superficies pleurales sin alteraciones. Leve derrame pericárdico. Árbol traqueo-bronquial principal permeable. Pulmones sin imágenes de condensación. Nódulo de 4 mm en el segmento basal lateral del LII (imagen 163), inespecífico. No se observan otros nódulos mayores de 3 mm. Esqueleto torácico sin lesiones.
IMPRESIÓN: Sin hallazgos sugerentes de vasculitis. Leve derrame pericárdico.